ANTECEDENTES CLÍNICOS: Sospecha de enfermedad pulmonar difusa. Disnea. Crépitos bibasales.
DESCRIPCIÓN DE HALLAZGOS: Tráquea y bronquios permeables. Bronquiectasias bilaterales, predominantemente cilíndricas en ambos lóbulos inferiores y en menor magnitud en el lóbulo superior derecho. Atelectasia parcial del lóbulo medio y bandas parenquimatosas de disminución de volumen en el segmento anterior del lóbulo superior derecho, língula y en los lóbulos inferiores. Leves cambios fibrosos periféricos en la base a los lóbulos inferiores, mayor a derecha. No se observan focos de condensación ni nódulos sospechosos. Tenue patrón en mosaico que se acentúa con los cortes en espiración, compatible con atrapamiento aéreo. Nódulo con densidad de tejido adiposo en la superficie pleural izquierda, de 20 mm. Placas de ateroma en la pared aórtica. Tronco de la arteria pulmonar de calibre normal, mide 26 mm. Corazón de tamaño normal. No se observan linfonodos mediastínicos o hiliares aumentados de tamaño. Glándula tiroidea aumentada de volumen. Fractura por aplastamiento del cuerpo vertebral de T9. Hernias de Bochdalek con contenido adiposo
IMPRESIÓN DIAGNÓSTICA: Bronquiectasias bilaterales y signos de obstrucción de la vía aérea distal. Atelectasia parcial del lóbulo medio. Leves cambios fibrosos basales. Pequeño lipoma pleural izquierdo.